Tomografía computada de tórax
Descripción de hallazgos: Árbol tráqueo-bronquial principal permeable. Grandes vasos mediastínicos de trayecto y calibre normal. Algunas placas de ateroma calcificada aorticas. Pulmones bien insuflados, sin imágenes de condensación. Opacidad alargada subpleural de 3 mm en el lóbulo medio, posiblemente linfonodo. Opacidades lineales de aspecto atelectasico bibasales. No se observa derrame pleural. No se observa linfonodos mediastínicos aumentados de tamaño. Corazón de tamaño normal. Calcificación de arterias coronarias. Cambios degenerativos de columna dorsal. Lesión focal en T10, osteoblástica, de 16 mm sugerente de hemangioma.
Impresión diagnóstica: Sin evidencia de diseminación torácica Nódulo sugerente de linfonodo en lóbulo medio. Ateromatosis coronaria y aortica.